Informe de TC de tórax

Descripción de hallazgos:
Árbol tráqueo-bronquial principal permeable. Atelectasias segmentarias basales posteriores bilaterales. Derrame pleural bilateral de moderada cuantía. No se observa linfonodos mediastínicos aumentados de tamaño. Grandes vasos mediastínicos de trayecto y calibre normal. Calcificaciones parietales aórticas, de los troncos arteriales supraaórticos, de las arteria coronarias y valvulares. Corazón de tamaño normal. Severo derrame pericárdico. Ascitis.

Impresión diagnóstica:
Severo derrame pericárdico. Atelectasias segmentarias basales posteriores bilaterales. Derame pleural bilateral de moderada cuantía. Pequeño nódulo sólido del LSD. Ateromatosis cálcica aórtica, supraaórtica y de arterias coronarias.